Hallazgos:
Árbol traqueo-bronquial principal permeable. Pulmones sin imágenes de condensación ni nódulos. Superficies pleurales y pericardio sin alteraciones. Corazón aumentado de tamaño. Prótesis valvular aortica. La pared lateral del VD se observa adosada hacía anterior en el esternón separado de este hasta 3 mm Grandes vasos mediastínicos de trayecto y calibre normales. No se observan calcificaciones en la pared aórtica. Plano de sutura en la unión sinotubular. No se observan linfonodos mediastínicos aumentados de tamaño. Esqueleto torácico sin lesiones. Suturas metálicas del esternón, continuas. Marcapaso en región pectoral izquierda con electrodos continuos con sus extremos distales en AD y VD. Cable epicárdico abandonado.

Impresión diagnóstica:
Prótesis valvular aortica.